TOMOGRAFÍA COMPUTADA DE TÓRAX
HALLAZGOS: Árbol traqueo-bronquial principal permeable. Enfisema paraseptal de mayor cuantía en ambas bases, sin cambios. No se observan imágenes de condensación ni nódulos mayores de 6 mm. Leve derrame pleural izquierdo. Pericardio sin alteraciones. Corazón de tamaño normal. Grandes vasos mediastínicos de trayecto y calibre normales. Ateromatosis de la raíz aórtica, arco aórtico, vasos supraaórticos y arterias coronarias. No se observan linfonodos mediastínicos aumentados de tamaño. Espondilosis dorsal. Secuelas de fractura en la cuarta a la séptima costilla derechas.
IMPRESIÓN DIAGNÓSTICA: Leve enfisema paraseptal, estable. Leve derrame pleural izquierdo. Ateromatosis aortocoronaria.